Hallazgos: Las opacidades pulmonares difusas han disminuido en extensión al comparar con estudio previo, lo que es más evidente en las regiones basales de ambos lóbulos inferiores, donde previamente se observaba un compromiso más bien difuso y actualmente este compromiso es parcheado. No se observan nódulos pulmonares ni derrame pleural. Grandes vasos de trayecto y calibre conservado. Corazón de tamaño normal. No se observan adenopatías mediastínicas. Esófago distendido y con líquido en su interior.
Impresión diagnóstica: Disminución del compromiso pulmonar al comparar con estudio anterior.